Tomografía computada de tórax

Hallazgos:
Se ha instalado un tubo traqueal cuyo extremo distal se encuentra insinuado en el bronquio fuente derecho. Respecto a estudio previo ya no es visible el enfisema subcutáneo de la pared torácica. Árbol traqueo bronquial principal permeable. En el presente control se advierte condensación asociada a disminución de volumen que compromete los segmentos basales de ambos lóbulos inferiores y opacidades de distribución centro lobulillar en lóbulos superiores. Persiste un nódulo de forma irregular en el segmento apical del superior derecho, de 12 mm, sin variaciones. Ha aumentado un derrame pleural bilateral, material hiper denso en el plano pleural derecho (antecedentes de pleurodesis). Aorta, arteria pulmonar de calibre conservado, calcificaciones coronarias. Corazón de tamaño normal. Pericardio fino y sin derrame. Sonda enteral por esófago torácico con extremo distal dirigido hacia el abdomen. Defecto de llene parcial de la vena yugular interna derecha sugerentes de trombosis. Vía venosa subclavia izquierda con extremo distal en aurícula derecha. Aumento de tamaño nodular de la glándula tiroides.

Impresión:
Focos de condensación de ambos lóbulos inferiores. Derrame pleural bilateral que ha aumentado respecto a control previo. Signos de trombosis de vena yugular interna derecha, eventual complemento con ultrasonido - Doppler. Tubo traqueal avanzado hasta bronquio fuente derecho. Nódulo de lóbulo superior derecho.